TC de tórax
Hallazgos: Tráquea y bronquios principales permeables. El nódulo del segmento superior del lóbulo inferior izquierdo persiste de 3.5 mm (imagen 59). Persiste también el nódulo cisural a nivel de la língula que mide aproximadamente 3 mm (imagen 60). El nódulo descrito en segmento basal anterior del lóbulo inferior derecho impresiona como una impactación mucosa bronquiolar y no ha variado significativamente 3 mm (imagen 79). No observo nódulos sospechosos. Las estructuras vasculares mediastínicas son de calibre normal. Corazón de tamaño conservado. No observo derrame pleural ni pericárdico. No hay adenopatías mediastínicas.
Impresión: Control de nódulos pulmonares estables.